TC de tórax
Hallazgos: Obstrucción intestinal por hernia inguinal, resección intestinal, Obs colección intraabdominal. Hallazgos. Artefacto por movimiento, que disminuye la calidad de imagen. Vía aérea principal permeable. No se observa focos de condensación. Atelectasias segmentarias en los lóbulos inferiores, con mayor compromiso a derecha. Leve enfisema pulmonar paraseptal. No se observa nódulos pulmonares de morfología sospechosa. No se observa derrame pleural ni adenopatías. Grandes vasos mediastínicos permeables y de calibre conservado. Placas de ateroma parcialmente calcificadas parietales aórticas. Corazón de tamaño normal. No se observa derrame pericárdico. Aumento difuso de tamaño de la glándula tiroides. Sonda enteral avanzada a estómago. Catéter yugular derecho con extremo en vena cava superior. Sin lesiones óseas de carácter agresivo.
Impresión: Atelectasias bibasales. Leve enfisema pulmonar. Ateromatosis aórtica. Bocio difuso.